TC de tórax
Descripción de hallazgos: Árbol tráqueo-bronquial principal permeable. Amputación por contenido hipodenso del bronquio principal de la língula y de los bronquios segmentarios/subsegmentarios del LID, posiblemente por tapones mucosos. Extensos focos de condensación que comprometen la lingula y el LII. Opacidades micronodulares peribroncovasculares confluentes en el LSI, asociado a leve engrosamiento de intersticio axial y periférico, hallazgo inespecífico. Bandas atelectásicas basales derechas. Dos nódulos pulmonares sólidos en el lóbulo inferior derecho (imágenes 167 y 183), de hasta 5 mm. Moderado derrame pleural izquierdo, de densidad homogénea, sin engrosamiento de la pleura. No se observa derrame pericárdico. Los lúmenes de la arteria interlobar derecha y la arteria lobar superior derecha, con extensión a ramas segmentarias/subsegmentarias se encuentran ocupados por defectos de llene hipodensos centrales, asociados a aumento del calibre de los vasos. La arteria pulmonar a nivel de la bifurcación y el resto de los vasos mediastínicos son de calibre y trayecto normales. Ateromatosis calcificada aórtica y en el origen de la arteria subclavia derecha. Cardiomegalia y aparente engrosamiento del septo interventricular. Adenopatías mediastínicas paratraqueales inferiores, hiliares izquierdas, subcarinales y en el hilio derecho, donde tienden a confluir formando un conglomerado de bordes mal definidos, que mide aproximadamente 30 x 36 mm. Aumento tamaño del lóbulo tiroídeo derecho, con una imagen nodular de densidad heterogénea, que se extiende al mediastino superior. Alteración de la densidad ósea torácica, con compromiso mixto esternal y de cuerpos vertebrales dorsales y lumbares. Pequeño nódulo sólido mamario izquierdo de 10 mm, inespecífico. Nódulo hipodenso del lóbulo hepático izquierdo de 20 mm, de aspecto quístico.
Impresión diagnóstica: Tromboembolismo pulmonar de aspecto reciente derecho, sin signos de sobrecarga ventricular derecha. Extensos focos de condensación que comprometen língula y LII. Moderado derrame pleural izquierdo. Adenopatías mediastínicas, subcarinales e hiliares bilaterales. Compromiso óseo torácico de aspecto secundario, según lo descrito. Cardiomegalia. Ateromatosis calcificada aórtica y en el origen de la arteria subclavia derecha. Nódulo tiroideo derecho.